Informe de TC de tórax

Hallazgos:
Derrame pleural izquierdo basal y postero medial, de moderada cuantía. El drenaje pleural izquierdo no guarda relación con el derrame. Condensacion parcial del lobulo inferior izquierdo, posiblemente por atelectasia pasiva. CVC en vena cava superior. Aumento de volumen y edema de partes blandas en hemitórax izquierdo, con colecciones hidroaéreos. Árbol tráqueo-bronquial principal permeable. Grandes vasos mediastínicos de trayecto y calibre normal. No se observa linfonodos mediastínicos aumentados de tamaño. Corazón de tamaño normal. Numerosas fracturas costales izquierda y fractura escapular izquierda.

Impresión diagnóstica:
Derrame pleural izquierdo. Fracturas costales y escapular izquierda. Colección de la pared torácica izquierda.